Informe de TC de tórax
Hallazgos: Árbol tráqueo-bronquial principal permeable. Pulmones bien insuflados, sin imágenes de condensación ni nódulos. No se observa derrame pleural. No se observa linfonodos mediastínicos aumentados de tamaño. Grandes vasos mediastínicos de trayecto y calibre normal. Corazón de tamaño normal, sin derrame pericárdico. Catéter que ingresa por vena subclavia derecha con extremo distal en vena cava superior.
Impresión diagnóstica: Examen sin hallazgos patológicos.